TC de tórax

Hallazgos:
Vía aérea principal permeable. Engrosamiento bronquial difuso bilateral y algunas imágenes de impactación mucosa de predominio bibasal. En ambos lóbulos inferiores, se observa discretas opacidades en vidrio esmerilado, de distribución parcheada, asociadas a nódulos centrolobulillares y escasas imágenes de árbol en brote, de predominio en el segmento basal posterior derecho. Atelectasias subsegmentarias bibasales y del segmento lingular inferior. No se identifica focos de condensación ni nódulos pulmonares sospechosos. No se observa derrame pleural ni pericárdico. Corazón de tamaño normal, con calcificaciones en el plano valvular aórtico y mitral. Ateromatosis calcificada aortocoronaria y de vasos supraaórticos. Grandes vasos mediastínicos de calibre normal. No se identifican adenopatías mediastínicas, con algunos linfonodos calcificados. Esqueleto torácico sin lesiones infiltrativas. Espondilosis dorsal multisegmentaria con calcificación del ligamento longitudinal anterior.

Impresión:
Engrosamiento bronquial difuso bilateral, con imágenes de impactación mucosa, asociado a opacidades en vidrio esmerilado y nódulos centrolobulillares bibasales, de predominio en el segmento basal posterior derecho, posiblemente en contexto inflamatorio-infeccioso de la vía aérea pequeña. Atelectasia subsegmentaria bibasales y lingular inferior. Ateromatosis calcificada aortocoronaria y de vasos supraaórticos.